TC de tórax

Hallazgos:
Árbol tráqueo-bronquial principal permeable. Grandes vasos mediastínicos de trayecto y calibre normal. Pulmones bien insuflados, sin sombras de condensación. Nódulo calcificado en el segmento basal anteromedial del LIII de 3 mm. Nodulo solido periferico de 3 mm en el segmento basal anteromedial del LII. Nodulo solido de 4 mm en el segmento basal medial del LID Fenómenos de fibrosis periosteofitos en el segmento basal medial del LID. No se observa derrame pleural. No se observa linfonodos mediastínicos aumentados de tamaño. Corazón de tamaño normal.

Impresión:
Nodulos pulmonares de naturaleza indeterminada en ambos lóbulos inferiores. Nodulo calcificado de aspecto benigno.